TC DE TÓRAX
HALLAZGOS: Aorta torácica permeable y de calibre normal, no se observa flap de disección, hematoma intramural ni cambios inflamatorios perivasculares. Placas de ateroma de predominio no calcificado en la aorta descendente. Válvula aórtica tricúspide. Troncos supraaórticos, tronco celíaco, arteria mesentérica superior y arterias renales permeables. El origen de las arterias coronarias es normal. Corazón con dilatación de la aurícula izquierda. No se observa derrame pericárdico. Calcificaciones en arterias coronarias. Tronco de la arteria pulmonar de calibre normal, sin trombos en sus ramas principales. No se observa derrame pleural, tampoco adenopatías; algunos linfonodos del mediastino están calcificados. Vía aérea principal permeable, imagen nodular en la pared lateral izquierda la tráquea, posiblemente secreciones. Dilatación bronquial cilíndrica bilateral, con predominio en lóbulo medio y lóbulos inferiores. No se observa focos de condensación. Nódulo pulmonar sólido adyacente a la cisura mayor en el segmento posterior del lóbulo superior derecho, alargado, de 13 x 26 mm, volumen 1,43 ml. No se observa lesiones óseas de carácter agresivo. Hemangioma vertebral dorsal bajo. Cálculos calcificados en el lumen vesicular.
IMPRESIÓN: Ateromatosis aortocoronaria. Dilatación de la aurícula izquierda. Nódulo pulmonar del lóbulo superior derecho, de naturaleza indeterminada. Bronquiectasias bilaterales. Colelitiasis.